TC de tórax
Antecedentes clínicos de chequeo cardiovascular. Hallazgos. La emergencia y trayecto coronarios son habituales. El score de calcio es de 0 UA. No se observa alteraciones parenquimatosas pulmonares ni derrame pleural. Corazón de tamaño normal. Mediastino sin alteraciones visibles. Tiroides levemente aumentada de tamaño, con pequeños nódulos hipodensos bilaterales. Pequeña lesión focal hipodensa hepática en segmento VII, posiblemente quiste.
Impresión: Score de calcio de 0 UA (bajo riesgo).